Hallazgos:
Árbol traqueo-bronquial principal permeable. No se observa focos de condensación. Imágenes nodulales subpleurales bilaterales, que desaparecen en adquisición en prono. Pequeño nódulo subpleural de 4 mm en el segmento posterior del lóbulo superior izquierdo (imagen 92), sin cambios desde 2014. No han aparecido otros nódulos. Cambios cicatriciales de lobectomía inferior derecha, sin cambios. Clips quirúrgicos en mediastino e hilio derecho. Corazón de tamaño normal, no se identifica derrame pericárdico. Grandes vasos mediastínicos de trayecto y calibre normales. No se observa linfonodos mediastínicos mayores de 10 mm. Reservorio pectoral izquierdo con extremo distal en vena cava superior. Esqueleto torácico sin lesiones traumáticas ni infiltrativas evidentes.

Impresión diagnóstica:
Control de cáncer pulmonar derecho operado, sin evidencia de compromiso intratorácico.